TC DE TÓRAX
HALLAZGOS: Examen técnicamente adecuado, con buena opacificación de la arteria pulmonar y sus ramas. Extensos defectos de llene compatibles con trombos de aspecto agudo que comprometen parcialmente la arteria pulmonar derecha, la rama lobar inferior izquierda, y numerosos segmentos comprometiendo todos los lóbulos pulmonares. Tronco de la arteria pulmonar de 29 mm de diámetro. Aumento de tamaño del ventrículo derecho con una relación VD/VI mayor a 1. Además se aprecia rectificación septal con leve incurvación de convexidad izquierda. Pulmones sin imágenes de condensación ni imágenes que sugieran infartos pulmonares. Grandes vasos mediastínicos sin alteraciones. No se observan linfonodos mediastínicos aumentados de tamaño. Superficies pleurales y pericardio sin alteraciones. Árbol traqueo-bronquial principal permeable. Esqueleto torácico sin lesiones.
IMPRESIÓN: Extenso tromboembolismo pulmonar bilateral de aspecto agudo con signos de sobrecarga ventricular derecha.